Informe de TC de tórax
Hallazgos: Vía aérea central permeable. Estructuras vasculares mediastínicas de trayecto y calibre normales. No se observa linfonodos mediastinicos aumentados de tamaño. Nodulo solido paracisural de 2 mm en el LID (imagen 152). Dos nodulos solidos de 3 mm en el LSD (imagen 64 - 73) Superficie pleural lisa. Corazón de tamaño normal. Pericardio fino. Nodulo mamario inferior izquierdo de 12 mm
Impresión diagnóstica: Pequeños nódulos pulmonares inespecíficos. Nodulo mamario izquierdo